Hallazgos: Válvula aórtica tricúspide, con moderada calcificación de sus velos velos (score 3), de movilidad limitada Los diámetros de la raíz aórtica son: Anillo: 29 x 24,9 mm. Área 5,29 mm². Perímetro del anillo: 8,43 cm. Porción sinusal mide 35.9 mm. Altura del anillo a la coronaria izquierda es de 14,9 mm y a la coronaria derecha 18 mm. En unión seno tubular mide 30.09 mm. Aorta ascendente tubular alcanza 34.1 mm. En el eje ilio femoral derecho el diámetro mínimo es de 9 mm a nivel de la femoral común, sin áreas de estenosis. Calcificación parietal moderada a nivel de la arteria femoral común. Placa de ateroma mixta en la arteria femoral común. Moderada tortuosidad en segmento ilíaco. El diámetro mínimo en el eje ilio femoral izquierdo es de 8.8 mm en segmento femoral común. Paredes vasculares moderadamente calcificadas, sin áreas de estenosis, moderada tortuosidad en el segmento ilíaco. Troncos supraaórticos permeables y de calibre conservado. Placas de ateroma calcificadas en el tronco braquiocefálico, tercio proximal de la arteria subclavia derecha y subclavia izquierda, no significativas. Numerosas placas ateromatosas calcificadas parietales en aorta ascendente, arco y aorta abdominal., El nacimiento de arterias coronarias es normal, con dominancia izquierda. Ateromatosis cálcica con enfermedad difusa severa de arterias coronarias nativas. Bypass LIMA a ADA amplio y permeables. Puente aorto coronario a circunfleja permeable, con algunas calcificaciones parietales. Puente aortocoronario a la diagonal permeable, presenta estenosis significativa en su trayecto medio. Puente aortocoronario a la circunfleja ocluido. Corazón aumentado de tamaño a expensas de las cavidades izquierdas. No se observan trombos intracavitarios. La arteria pulmonar aumentado de calibre mide 30 mm. En el territorio vascular pulmonar no se observan evidentes defectos de llene que sugieran trombos. No se observan adenopatías hiliares o mediastínicas. Tráquea y bronquios permeables, de calibre normales. No se observan imágenes de condensación. Opacidades de retículo intralobulillar periféricas en ambos lóbulos inferiores y LM. No se observa panalización. Derrame pleural izquierdo leve. Estructura ósea sin lesiones destructivas o infiltrativas. Cambios degenerativos de columna.
Impresión diagnóstica: Leve esclerosis cálcica severa de la válvula aórtica. Ateromatosis aortocoronaria. Accesos vasculares iliofemorales de amplitud suficiente.